Hallazgos: Adecuada opacificación de la arteria pulmonar y sus ramas. No se identifican defectos de llenado en tronco de la arteria pulmonar ni en sus ramas. Tronco de la arteria pulmonar de calibre normal. Aorta y restantes grandes vasos del mediastino de calibre normal . Ateromatosis aortocoronaria y de troncos supraaórticos, en especial se identifica una estenosis de aproximadamente 50% en el origen de la arteria subclavia izquierda. Corazón de tamaño normal. No se observa derrame pericárdico. Linfonodos mediastínicos de tamaño normal. Superficies pleurales lisas. No se observa derrame pleural. Vía aérea principal permeable. Múltiples nódulos centrolobulillares bilaterales en vidrio esmerilado, de predominio bibasal, más numerosos a izquierda, algunos con tendencia a confluir. Nódulos tiroideos bilaterales de hasta 34 mm, a derecha con extensión intratorácica. Hernia hiatal por deslizamiento. Esqueleto torácico sin lesiones significativas.
Impresión: Examen sin evidencias de tromboembolismo pulmonar. Múltiples nódulos centrolobulillares en vidrio esmerilado bilaterales, concordantes con diagnóstico de referencia. Parece menos probable enfermedad de vía aérea pequeña. Ateromatosis aortocoronaria y de troncos supraaórticos, con estenosis de aproximadamente 50% en el origen de la arteria subclavia izquierda. Bocio multinodular con extensión intratorácica. . Hernia hiatal.